INFORME DE TC DE TÓRAX
HALLAZGOS: Árbol traqueo-bronquial principal permeable. No se observan focos de condensación ni nódulos sospechosos. Superficies pleurales y pericardio sin alteraciones. Corazón de tamaño normal . Vasos coronarios con calcificaciones parietales. Grandes vasos mediastínicos permeables y de calibre conservado. Adenopatías paratraqueales bilaterales, subcarinales, paraaórticas e hiliares bilaterales, la de mayor tamaño paratraqueal inferior derecha de 13 mm de diámetro. También identifican adenopatías axilares y cervicales bajas bilaterales de morfología redondeada y de hasta 10 mm de diámetro menor. Linfonodos paracardíaco derecho y retrocrurales bilaterales de hasta 5 mm. Esqueleto torácico sin lesiones traumáticas ni agresivas evidentes.
IMPRESIÓN: Adenopatías mediastínicas, hiliares, cervicales bajas y axilares bilaterales, de naturaleza indeterminada. Considerar síndrome linfoproliferativo. Ateromatosis coronaria.